Informe de TC de tórax
Hallazgos: Dehiscencia de esternotomía media, con moderada colección en la zona de sutura y en mediastino retroesternal. Corazón de tamaño normal. Cambios post cirugía revascularización miocárdica. Leve derrame pericárdico. Atelectasia parcial y bronquiectasias en los lóbulos superiores. Derrame pleural izquierdo moderado asociado a condensación atelectásica en el lóbulo inferior. Condensación de aspecto atelectásico en el lóbulo inferior derecho. Enfisema subcutáneo derecho leve. Tubo de drenaje pleural derecho en la cisura. Tubo traqueal bien posicionado.
Impresión: Dehiscencia de sutura de esternotomía. Colección líquida extensa en el mediastino. Moderado derrame pleural izquierdo. Condensación atelectásica en ambos lóbulos inferiores. Atelectasia parcial y cambios cicatriciales en lóbulos superiores.